Informe de TC de tórax
Descripción de hallazgos: Árbol traqueo-bronquial principal permeable, con algunas secreciones en la tráquea. Engrosamiento difuso de las paredes bronquiales. Pulmones sin imágenes de condensación ni nódulos mayores de 5 mm. Pequeño nódulo calcificado de 3 mm en segmento anterior del LSI, benigno. Escasos cambios fibróticos subpleurales costovertebrales basales posteriores. Corazón de tamaño normal. Extensas calcificaciones en arterias coronarias. Leve derrame pericárdico. Grandes vasos mediastínicos de calibre normal. Aorta tortuosa, con calcificaciones parietales del arco y porción descendente y del origen de los troncos supraaórticos, especialmente en la subclavia izquierda. No se observa linfonodos mediastínicos aumentados de tamaño. Linfonodo hiliar derecho de 9 mm. Cambios degenerativos de la columna dorsal. No se observa lesiones traumáticas ni infiltrativas. En el retroperitoneo, en el espacio suprarrenal izquierdo se identifica extensa masa con densidad de partes blandas, de límites parcialmente definidos, homogénea, que engloba la aorta, el tronco celíaco, parcialmente la arteria mesentérica superior y los vasos renales izquierdos e infiltra el pilar diafragmático izquierdo. Contacta el fondo gástrico y la porción anterior de los cuerpos vertebrales lumbares superiores. Lesión hipodensa del polo inferior renal derecho, de 4.4 cm y otros similares de menor tamaño en el riñón izquierdo, que posiblemente corresponden a quistes.
Impresión diagnóstica: Examen sin evidencias de diseminación torácica del primario conocido. Masa retroperitoneal, según lo descrito. Ateromatosis aortocoronaria. Posibles quistes renales.